Informe de TC de tórax
Descripción de hallazgos: Árbol traqueo bronquial principal permeable. Masa de bordes lobulados y bien definidos, de morfología alargada, en segmento medial de lóbulo medio, de 30 mm en eje longitudinal, en relación a estructuras bronquiales dilatadas. No se observa nódulos sospechosos ni focos de condensación. Derrame pleural bilateral de leve cuantía. Estómago ascendido al mediastino posterior, rotado en sentido órgano - axial, junto a ángulo esplénico del colon y a abundante tejido adiposo, desplazando la aorta hacia lateral. Corazón de tamaño comentado, por crecimiento de la aurícula izquierda. No se observa derrame pericárdico. Extensas calcificaciones en el anillo mitral. Calcificaciones en arterias coronarias. La pared de la región apical del VI está adelgazada y presenta una imagen lineal hipodensa en el subendocardio. Vasos supraaórticos elongados, con dilatación del origen del tronco braquiocefálico, carótida derecha y aorta con placas de ateroma algunas calcificadas y otras hipodensas. Tronco de arteria pulmonar de calibre normal. No se observa linfonodos aumentados de tamaño. Esqueleto torácico sin lesiones infiltrativas. Severo aplastamiento de cuerpo vertebral de L1, con pérdida de alineamiento del muro posterior y retropulsión del cuerpo vertebral, comprimiendo el canal raquídeo. Secuela de fractura del quinto arco costal anterior derecho. Sonda enteral con extremo distal en estómago. Catéter yugular derecho con extremo distal en vena cava superior.
Impresión diagnóstica: Nódulo del lóbulo medio, por sus características impresiona corresponder a un broncocele. Derrame pleural bilateral de leve cuantía. Gran hernia diafragmática, con ascenso gástrico y de colon al tórax, con vólvulo órgano - axial gástrico. Cardiomegalia y cambios de aspecto secuelar isquémico apicales en VI. Ateromatosis aórtica, coronaria y de vasos supraaórticos. Fractura de cuerpo vertebral de L1, con compresión del canal raquídeo.